Tomografía computada de tórax

Hallazgos:
Examen limitado por artefacto de movimiento respiratorio Aorta de calibre y trayecto conservado, con permeabilidad de sus ramas supraaórticas. Arteria pulmonar permeable, aumentada de calibre a nivel del tronco hasta 38 mm. Sus ramas lobares derecha e izquierda se observan permeables, de calibre y trayecto conservado, sin imágenes endoluminales sugerentes de trombos. Aumento de tamaño de aurícula izquierda. No se observan trombos intracavitarios Se observa válvula protésica a nivel de la válvula mitral. Tráquea y bronquios principales permeables. Opacidad en vidrio esmerilado en ambos campos pulmonares, asociado a engrosamiento septal compatible con edema Moderada cantidad de derrame pleural derecho y severo a izquierda Atelectasia pasiva de los segmentos del lóbulo inferior izquierdo En los cortes abdominales altos se observa higado disminuido de tamaño, con bordes nodulares y moderada cantidad de líquido libre intraabdominal.

Impresión diagnóstica:
Signos de edema pulmonar cardiogénico e hipertensión pulmonar. Derrame pleural bilateral, mayor a izquierda, con atelectasia pasiva de los segmentos basales izquierdos. Aurícula izquierda aumentada de tamaño. Signos de daño hepático crónico con moderada cantidad de líquido libre intraabdominal. Válvula mitral protésica